Tomografía computada de tórax
Hallazgos: Árbol tráqueo-bronquial principal permeable. Aorta ascendente aumentada de tamaño, mide 41 mm. Arteria pulmonar de calibre normal. Pulmones bien insuflados, sin imágenes de condensación. Se observan al menos cinco nódulos sólidos el mayor de ellos está en el LII de 8 mm (Im 75), los restantes están situados en el segmento anterior del LSD, segmentos superiores de ambos lóbulos inferiores. Opacidad peribronquial inespecífica en la língula. No se observa derrame pleural. Adenopatía paracardiáca de 7 nmm. No se observan otros linfonodos mediastínicos aumentados de tamaño. Corazón de tamaño normal. Mínimas placas calcificadas en aorco aórtico. Cambios degenerativos en columna dorsal.
Impresión diagnóstica: Nódulos pulmonares bilaterales de naturaleza indeterminada. Adenopatía paracardiaca.